TOMOGRAFÍA COMPUTADA DE TÓRAX
ANTECEDENTES CLÍNICOS: Neoplasia de páncreas. Estudio de diseminación.
HALLAZGOS: Tráquea y bronquios permeables. No se observan focos de condensación o nódulos sospechosos. Escasas imágenes de enfisema. Superficies pleurales normales. Aorta torácica y arteria pulmonar de calibre conservado. Corazón de tamaño normal. Linfonodos hiliares y mediastínicos sin alteraciones. No se observan lesiones óseas.
IMPRESIÓN: Examen sin hallazgos sugerentes de diseminación en el tórax.